Informe de TC de tórax
Hallazgos: Árbol traqueo-bronquial principal permeable. No se observa imágenes de condensación. Persiste banda atelectásica subsegmentaria en el lóbulo inferior izquierdo sin cambios. Han disminuido significativamente las opacidades nodulares centrolobulillares del segmento superior del lóbulo inferior izquierdo. Persiste opacidad en vidrio esmerilado de 9 mm en el segmento superior del lóbulo inferior derecho sin variaciones significativas. Ha aparecido una opacidad pulmonar subpleural poligonal en el segmento medial del lóbulo medio de 8 mm. Pequeños nódulos subpleurales y pulmonares periféricos bilaterales menores de 4 mm, sin cambios. Superficies pleurales y pericardio sin alteraciones. Corazón de tamaño normal. Grandes vasos mediastínicos de trayecto y calibre normales. Catéter venoso subclavio izquierdo con extremo distal en vena cava superior. Gran masa sólida cervical inferior, supraclavicular y de la pared torácica derecha y adenopatías mediastínicas y supraclaviculares sin cambios significativos. No se observan nuevas adenopatías. Esqueleto torácico sin lesiones.
Impresión: Disminución de las opacidades centrolobulillares descritas en examen previo. Pequeña opacidad pulmonar subpleural del lóbulo medio de reciente aparición, inespecífica. Resto del examen sin cambios significativos.